Tomografía computada de tórax
Hallazgos: Examen limitado parcialmente por hipoinsuflación. Tráquea y bronquios principales permeables. Leve engrosamiento de las paredes bronquiales en forma bilateral. No se observan focos de condensación. Tenues opacidades en vidrio esmerilado subpleurales en ambos lóbulos inferiores, de predominio en el aspecto posterior del lóbulo inferior derecho, que pudieran ser por decúbito e hipoinsuflación. Leve ascenso del hemidiafragma derecho, sin cambios. Algunos nódulos pulmonares bilaterales, sin cambios significativos de tamaño respecto al estudio previo. El mayor mide 4 mm y se ubica en la periferia del lóbulo inferior derecho (imagen 173). No se han agregado nuevos nódulos pulmonares de aspecto sospechoso. No se observa derrame pleural. Pericardio sin alteraciones. Algunos quistes aéreos aislados bilaterales, posiblemente enfisematosos. Pequeños granulomas calcificados bilaterales. Leve dilatación del tronco de la arteria pulmonar, que mide 33 mm, con relación Arteria pulmonar / aorta menor de 1. Restantes grandes vasos mediastínicos de calibre y trayecto conservados. Placas ateromatosas aórticas calcificadas. Corazón globalmente aumentado de tamaño. Calcificaciones en arterias coronarias y stents en vasos coronarios izquierdos. No se observan linfonodos mediastínicos aumentados de tamaño. Esqueleto torácico sin lesiones de aspecto agresivo evidentes. Pequeña hernia hiatal por deslizamiento. Marcapasos en pared torácica anterior izquierda con electrodos con sus extremos distales en aurícula y ventrículo derechos. Pequeño defecto diafragmático posterior bilateral con contenido adiposo.
Impresión diagnóstica: Cardiomegalia. Ateromatosis aortocoronaria Pequeños nódulos pulmonares bilaterales sin cambios.